HALLAZGOS: Sepsis de foco abdominal, sospecha de tromboembolismo pulmonar, de cirugía por colecciones intraabdominales. Hallazgos. Adecuado contraste de la arteria pulmonar y sus ramas, no se observa defectos de llene sugerentes de trombos. Tronco arterial pulmonar de calibre normal. Corazón de tamaño normal, sin derrame pericárdico. Aorta torácica permeable y de calibre conservado. Derrame pleural bilateral moderado mayor a izquierda, sin signos de loculación y con densidad de agua. Atelectasia parcial de los lóbulos inferiores. No se observaron adenopatías. Catéter yugular izquierdo con extremo distal en vena cava superior. Vía aérea principal permeable. No se observa neumotórax.
IMPRESIÓN: Sin evidencia tromboembolismo pulmonar. Derrame pleural bilateral moderado, mayor a izquierda. Atelectasia parcial de los lóbulos inferiores.